Tomografía computada de tórax

Hallazgos:
Árbol traqueo-bronquial principal permeable. Divertículo traqueal posterolateral derecho. No se identifica imágenes de condensación. Persiste sin variaciones desde 2008 pequeño nódulo de 3 mm en el segmento anterior del lóbulo superior derecho (imagen 85). No han aparecido nuevos nódulos pulmonares. Superficies pleurales y pericardio sin alteraciones. Corazón de tamaño normal. Grandes vasos mediastínicos de trayecto y calibre normales. No se observa linfonodos mediastínicos aumentados de tamaño. Mediastino anterior ocupado por tejido tímico, posiblemente por hiperplasia, sin variaciones significativas. Esqueleto torácico sin alteraciones significativas. Exostosis de alto arco costal anterior izquierdo. Bocio difuso.

Impresión diagnóstica:
Bocio difuso.